TC de tórax
Hallazgos: Traquea y bronquios permeables, de calibre conservado. Escasas secreciones traqueo - bronquiales. No se observan focos de condensación, masas pulmonares o nódulos sospechosos. Leve enfisema pulmonar. No se observa derrame pleural. Grandes vasos del mediastino de trayecto y calibre conservado. Corazón de tamaño normal. Linfonodos hiliares y mediastínicos sin alteraciones. En la pared torácica se observan lesiones líticas, ubicadas en la cuarta y sexta costilla izquierda, las inferiores insuflantes, con expansión de las corticales y esclerosis, sin reacción perióstica. No se observa aumento de partes blandas asociado. La lesión ubicada en el aspecto posterior de la sexta costilla presenta signos de una fractura antigua. También se observa compromiso del cuerpo vertebral con una lesión de similares características. El resto de la estructura ósea se observa normal. Pequeña hernia de Bochdalek izquierda, con contenido adiposo.
Impresión: Leve enfisema pulmonar. Lesiones óseas líticas de aspecto no agresivo, plantean como primera posibilidad un diagnóstico de displasia fibrosa poliostotica.